Tomografía computada de tórax
Hallazgos: Árbol traqueo-bronquial principal permeable. No se observa foco condensación. Nódulo subpleural en el segmento anterior de lóbulo superior derecho, con calcificación central, que mide 10 mm y otro de 3 mm calcificado, sin cambios. No han aparecido nuevos nódulos. No se observa derrame pleural. Corazón de tamaño normal. Pericardio sin alteraciones. Grandes vasos mediastínicos de trayecto y calibre conservados. Múltiples placas de ateroma mixtas aórticas. Ganglios hiliares bilaterales de hasta 8 mm, sin cambios. No han aparecido adenopatías mediastínicas ni axilares. En el esqueleto torácico no han aparecido lesiones óseas destructivas. Reservorio de quimioterapia en región pectoral derecha con extremo distal de catéter en vena cava superior. Pequeña hernia hiatal. Nódulo tiroideo derecho sin cambios.
Impresión: Ganglios hiliares aumentados de tamaño, sin variaciones. Hernia hiatal. Nódulos tiroideos bilaterales. Resto sin cambios